Informe de TC de tórax

Hallazgos:
Tráquea y bronquios principales permeables. Pulmones adecuadamente insuflados, sin imágenes de condensación pulmonar. No hay nódulos sospechosos. Nódulo calcificado menor a 2 mm en el segmento apical del lóbulo inferior derecho. Grandes vasos mediastínicos de calibre y trayecto conservado. El tronco de la arteria pulmonar mide 30 mm, la aorta ascendente mide 33 mm y la aorta descendente mide 28 mm, de diámetro mayor respectivamente. Ateromatosis cálcica en el origen de la arteria subclavia izquierda, en el cayado aórtico, la aorta descendente y en la aorta abdominal. Corazón de tamaño normal. Ateromatosis cálcica de las arterias coronarias. Pericardio sin alteraciones. No se identifican linfonodos mediastínicos ni hiliares aumentados de tamaño. Superficie pleural sin alteraciones. No se identifica derrame pleural ni neumotórax. Clips quirúrgicos de colecistectomía. Esqueleto óseo torácico sin alteraciones significativas.

Impresión:
Ateromatosis aórtica.